INFORME DE TC DE TÓRAX
HALLAZGOS: Árbol traqueo-bronquial principal permeable. Pulmones moderadamente insuflados, con bandas que corresponden a atelectasias subsegmentarias o bandas cicatriciales en ambos lóbulos inferiores, mayor a derecha, asociadas a escasas opacidades poco definidas en vidrio esmerilado, de aspecto inespecífico. No se observan nódulos sospechosos ni focos de condensación. Superficies pleurales y pericardio sin alteraciones. Corazón de tamaño normal. Grandes vasos mediastínicos de trayecto y calibre normales. El tronco de la arteria pulmonar mide 27mm. No se observan linfonodos mediastínicos aumentados de tamaño. Esqueleto torácico sin lesiones sospechosas. Puente óseo entre la 2 y 3 costilla izquierda.
IMPRESIÓN DIAGNÓSTICA: Bandas atelectásicas o cicatriciales basales bilaterales.